TC de tórax

Hallazgos:
Árbol tráqueo-bronquial principal permeable. Leve engrosamiento bronquial. Pulmones bien insuflados, sin imágenes de condensación . Nódulos sólidos de 7 y 5 mm en el segmento medial del lóbulo medio, de aspecto benigno (imagen 109 y 174 respectivamente). Otro nódulo sólido 5 mm en el mismo segmento, de naturaleza indeterminada (imagen 231). Nódulo calcificado de 5 mm en segmento posterior del lóbulo superior derecho, benigno (imagen 109). Atelectasia subsegmentaria basal posterior izquierda. Superficies pleurales y pericardio sin alteraciones. Ascenso hemidiafragmático izquierdo. Grandes vasos mediastínicos de trayecto y calibre normal. No se observa derrame pleural. Corazón de tamaño normal. No se observa linfonodos mediastínicos aumentados de tamaño. No se observan lesiones óseas traumáticas ni destructivas. Timo aumentado de tamaño, de hasta 29 mm de grosor, de contornos bien definidos, sin imágenes nodulares sospechosas.

Impresión:
Pequeños nódulos pulmonares inespecíficos. Hiperplasia tímica.